TC de tórax
Descripción de hallazgos: Árbol traqueo-bronquial principal permeable. Nódulos y masas pulmonares de distribución aleatoria bilaterales, de comportamiento variable (algunos han disminuido de tamaño y otros han aumentado). Los de mayor tamaño en el lóbulo inferior derecho (imagen 181), de 40 mm (antes 30 mm) y en la língula de 32 x 25 mm (media 35 x 28) ( imagen 163), sin cambios. No se observan focos de condensación. Superficies pleurales en pericardio sin alteraciones. Corazón de tamaño normal. Grandes vasos mediastínicos de trayecto y calibre normales. No se observa linfonodos mediastínicos aumentados de tamaño. Discreto aumento de tamaño de adenopatía hiliar derecha. Conglomerado de adenopatías cervicales inferiores izquierdas, de hasta 40 mm, sin cambios significativos. Reservorio de quimioterapia pectoral izquierdo, con extremo distal en vena braquiocefálica izquierda. Lesión osteolítica con componente de partes blandas, que compromete la escápula y la cabeza humeral izquierda, parcialmente visible en este estudio.
Impresión diagnóstica: Nódulos y masas pulmonares bilaterales compatibles con implantes secundarios, la masa del lóbulo inferior derecho de mayor tamaño que en estudio previo. Lesión osteolítica en la escápula y cabeza humeral izquierda. Conglomerado adenopático en la región cervical inferior izquierda, sin cambios significativos. Aumento de tamaño de adenopatía hiliar derecha.